TC de tórax

Descripción de hallazgos:
Árbol traqueo-bronquial principal permeable, con algunas secreciones endoluminales. No se observan imágenes de condensación. Persiste pequeño nódulo pulmonar de 4mm, en el segmento basallateral del lóbulo inferior derecho (imagen 85), sin cambios de tamaño respecto a examen previo. No se observan nuevos nódulo pulmonares mayores a 4 mm. Regresión de derrame pleural izquierdo, actualmente leve, homogéneo, con densidad en rango liquido, no tabicado, No se observan imágenes nodulares en la pleura. Reexpansión pulmonar del LII y segmento lingular del LSI Corazón de tamaño normal, pericardio fino. Ateromatosis cálcica coronaria y vasos supraaorticos Grandes vasos mediastínicos de trayecto normal. Tronco pulmonar mide hasta 29 mm en su eje axial. Aorta ascendente 32 mm en el mismo eje. Linfonodos supraclaviculares izquierdos aumentados de tamaño de hasta 13 mm, en su eje mayor, sin cambios significativos. Linfonodos axilares aumentados de tamaño de hasta 18 mm, en su eje mayor, sin cambios significativos. Se ha hecho evidente linfonodo paracardiaco, de hasta 10 mm. Linfonodos visibles hiliares y mediastínicas de hasta 10 mm. Pequeñas varices en esófago distal. No se observan lesiones traumáticas ni infiltrativas en el esqueleto torácico.

Impresión:
Leve derrame pleural izquierdo, de menor cuantía. Pequeño nódulo pulmonar derecho de naturaleza indeterminada, sin cambios de tamaño. Adenopatías supraclaviculares, axilares, paracardiaca, mediastínicas e hiliares bilaterales. Resto del examen sin cambios significativos.